HALLAZGOS:
Examen limitado por movimiento respiratorio del paciente, que no permite una adecuada visualización de ramas subsegmentarias. Se obtiene adecuado contraste en arteria pulmonar y sus ramas. El tronco de la arteria pulmonar mide 3,2 cm de diámetro. No identifico defectos de llene sugerentes de trombo. Cambios post quirúrgicos de segmentectomía basal derecha, donde se observa un extenso foco de condensación con una pequeña cavidad aérea y pequeña área de extravasación del medio de contraste. Pequeños focos de condensación en segmentos basales bilaterales asociado a mínimo derrame pleural. Arbol traqueobronquial principal permeable. Se observa estómago ascendido, observándose aproximdamente dos tercios de éste a nivel intratorácico. Enfisema subcutáneo en pared torácica derecha.

IMPRESIÓN:
Examen negativo para tromboembolismo pulmonar. Focos de condensación asociados a mínimo derrame pleural bilateral. Hernia hiatal deslizante. Cambios postquirúrgicos en lóbulo inferior derecho.